TC de tórax
Descripción de hallazgos: Traquea y bronquios principales permeables. No se identifica condensación ni nódulos pulmonares. Superficies pleurales lisas. Corazón de tamaño normal. Pericardio sin alteraciones. Grandes vasos mediastínicos de calibre conservado. El tronco de la arteria pulmonar mide 21 mm. No se visualizan linfonodos mediastínicos aumentados de tamaño. Esqueleto óseo sin alteraciones.
Impresión diagnóstica: Examen sin hallazgos de significado patológico.